Informe de TC de tórax

Hallazgos:
Enfisema paraseptal y centro-acinar. No se observa signos de fibrosis pulmonar. En las bases pulmonares se observan algunas zonas en vidrio esmerilado que desaparecen al colocar al paciente en decúbito prono, por lo que corresponden solo a fenómenos hipoventilatorios. Abundantes placas calcificadas en las paredes aórticas. Cámaras cardíacas de tamaño normal. Hernia hiatal. No se observa derrama pleural. No se observa derrame pericárdico. En los cortes inferiores, que incluyen abdomen, se observan grandes formaciones quísticas corticales en ambos riñones.

Impresión:
Enfisema pulmonar.